TC de tórax

Antecedentes clínicos:
CA de colon etapa IV. Se compara con tomografía de febrero de 2017 y PET/CT de octubre de 2017.

Descripción de hallazgos:
Tráquea y bronquios permeables, de calibre conservado. No se observan focos de condensación o nódulos sospechosos. Los pequeños nódulos descritos previamente no presentan cambios. No se observa derrame pleural. Vía venosa en vena cava superior. Arteria pulmonar de trayecto y calibre conservado. La aorta ascendente mide hasta 40 mm.. Placas de ateroma parietales en el cayado y aorta descendente. Aterosclerosis coronaria. Corazón de tamaño normal. No se observan adenopatías hiliares o mediastínicas. Estructura ósea sin lesiones destructivas o infiltrativas.

Impresión diagnóstica:
Examen sin hallazgos sugerentes de diseminación en el tórax.